Informe de TC de tórax

Hallazgos:
Traquea y bronquios principales permeables. En el lóbulo medio se identifican dos nódulos pulmonares de 4 mm cada uno, en el segmento medial y lateral. No hay signos de enfermedad intersticial. No observo adenopatías mediastínicas ni hiliares. Corazón y vasos del mediastino de calibre y trayecto normal.

Impresión:
Pequeños nódulos pulmonares de aspecto indeterminado.